TOMOGRAFÍA COMPUTADA DE TÓRAX
DESCRIPCIÓN DE HALLAZGOS: Se obtuvo adecuada opacificación de la arteria pulmonar y de las ramas principales, observando defectos de llene compatibles con trombos, que comprometen arteria interlobar derecha, ramas segmentaria apical , basal posterior y lateral del lobulo inferior de este lado, ademas de las ramas para los segmentos apical y posterior del lóbulo superior derecho ; a izquierda, existe compromiso de los segmentos basales y de la lingula. Arteria pulmonar de diámetro normal. Corazon de tamaño normal.Relación ventrículo derecho-ventriculo izquierdo es menor a 1. No hay derrame pericardico. Varios linfonodos mediastinicos superiores, con diámetro menor no aumentado. Focos de condensación - atelectasia bibasales. No hay neumotorax. No se identifica derrame pleural.
IMPRESIÓN: Tromboembolismo pulmonar bilateral.